TC de tórax
Hallazgos: Árbol traqueobronquial principal permeable. Escasas secreciones en la tráquea. Leve engrosamiento bronquial difuso. No se observan focos de condensación ni han aparecido nódulos pulmonares de aspecto sospechoso. Algunas pequeñas opacidades en vidrio esmerilado agrupadas en ambos lóbulos superiores y en el lóbulo medio. Leve enfisema pulmonar paraseptal. Tenue patrón de atenuación en mosaico pulmonar bilateral, pudiera reflejar enfermedad de vía aérea pequeña. Grandes vasos mediastínicos de trayecto y calibre normal. Ateromatosis cálcica y no cálcica aórtica. Corazón de tamaño normal, sin derrame pericárdico. No han aparecido linfonodos mediastínicos aumentados de tamaño. Nódulo tiroideo derecho de 6 mm. Sin lesiones óseas de aspecto agresivo. Reservorio de quimioterapia en hemitórax izquierdo, con catéter con extremo distal en vena cava superior.
Impresión: Sin evidencia de diseminación secundaria en el tórax de primario conocido. Pequeñas opacidades en vidrio esmerilado pulmonares bilaterales, de probable etiología inflamatoria - infecciosa. Ateromatosis cálcica aórtica. Nódulo tiroideo derecho. Mínimo enfisema pulmonar.